Descripción de hallazgos: Adecuado contraste de la arteria pulmonar y sus ramas, sin identificarse trombos. Tronco arterial pulmonar de calibre normal. Corazón de tamaño normal, no se observa derrame pericárdico. Aorta torácica de calibre normal, con extensas placas de ateroma parcialmente calcificadas parietales, varias de superficie ulcerada en el arco y aorta descendente. Leve derrame pleural bilateral. Adenopatías cervicales inferiores, mediastínicas e hiliares bilaterales, varias cervicales inferiores, prevasculares izquierdas y subaórticas han disminuido de tamaño pero otras han aumentado. Han aparecido tejido con densidad partes blandas retrocrural bilateral, mayor a izquierda, rodeando la aorta descendente. Vía aérea principal permeable, con secreciones en el bronquio fuente izquierdo. Han aparecido múltiples focos de relleno alveolar nodulares confluentes, algunos retráctiles, otros cavitados, asociados a opacidades en vidrio esmerilado y engrosamiento septal nodular bilateral. Leve enfisema paraseptal. No se observa lesiones óseas de carácter agresivo. Cálculos calcificados en el lumen vesicular. Adenopatías retroperitoneales.
Impresión: Sin evidencia tromboembolismo pulmonar. Aparición de compromiso alveolar e intersticio- nodular pulmonar bilateral, que puede ser de origen metastásico. Adenopatías cervicales inferiores, mediastínicas e hiliares, algunas de menor tamaño y otras en aumento o. Leve derrame pleural bilateral. Ateromatosis aórtica.